Informe de TC de tórax
Hallazgos: Engrosamiento nodular de la tráquea, con discreto aumento en relación a estudio previo, árbol bronquial principal permeable. Cambios postquirúrgicos y elementos de sutura en el pulmón derecho. La masa pulmonar basal derecha descrita en el estudio previo ha aumentado de tamaño, alcanzando 42 mm en su diámetro mayor (previo 36 mm), contacta ampliamente las estructuras broncovasculares adyacentes Adyacentes a la masa, se han hecho evidentes 3 nódulos sólidos, el mayor de 16 mm. Ha aparecido una masa subpleural pulmonar de 38 mm en su diámetro mayor. Se mantienen sin cambios significativos los pequeños nódulos en el lóbulo superior derecho (imagen 130 y 172) y el lóbulo inferior izquierdo (imagen 178 y 229), No se observa focos de condensación. No se observa derrame pleural ni neumotórax. Corazón de tamaño normal. No se observa derrame pericárdico. Grandes vasos mediastínicos de calibre y trayecto conservado. El tronco de la arteria pulmonar mide 24 mm. Ateromatosis calcificada del arco aórtico. No se observa linfonodos mediastínicos aumentados de tamaño. Secuelas de fractura del cuarto y quinto arco costal derecho. Espondilosis dorsal.
Impresión: Masa pulmonar del lóbulo inferior derecho de significativo mayor tamaño y aparición de nueva masa y nódulos pulmonares a derecha. Engrosamiento nodular de la tráquea. Resto sin cambios significativos.